Informe de TC de tórax

Descripción de hallazgos:
El árbol tráqueo bronquial principal se observa permeable. Las estructuras vasculares mediastínicas no presentan alteraciones salvo algunas placas calcificadas en las paredes aórticas. En mediastino medio se observa linfonodos paratraqueales y aorto pulmonares todos menores de 10 mm en eje menor. Discreto aumento de tamaño de las cámaras cardiacas. El lóbulo inferior izquierdo se observa disminuido de volumen. En su segmento superior, presenta un nódulo completamente calcificado para-cisural de aproximadamente 8 mm de diámetro. En relación a este se observa un fino tracto lineal hacia la superficie pleural. En el segmento basal antero medial y basal lateral de este lóbulo se observa también algunas bandas densas de aspecto residual que convergen en un nódulo de 3 cm. de diámetro en el eje mayor. En el polo inferior de este nódulo se observa gruesas calcificaciones. En cortes finos de 1 mm se observa algunas pequeñas áreas con densidad grasa en su espesor. Los contornos de este nódulo se observan algo irregulares por las bandas lineales que convergen hacia el. Al menos dos bronquios subsegmentarios se observan amputados por este nódulo. Pequeñas calcificaciones pleurales diafragmáticas izquierdas

Impresión:
Nódulo pulmonar del lóbulo inferior izquierdo. La presencia de calcificaciones y grasa en su espesor hace plantear la posibilidad de un hamartoma, sin embargo los otros hallazgos asociados ( contornos irregulares, bandas parenquimatosas que confluyen hacia él, nódulo satélite calcificado, disminución de volumen del lóbulo) sugieren más bien una lesión granulomatosa residual. Por otro lado, las calcificaciones son periféricas, de modo que no es posible descartar con absoluta certeza una neoplasia adyacente a una lesión residual.